Hallazgos: Control post tratamiento de hematoma intramural de aorta torácica descendente con prótesis endovascular que se extiende desde la aorta torácica proximal hasta el nivel del diafragma, observándose permeable y de buen calibre, con exclusión completa del hematoma, sin signos de trombosis ni filtración del medio de contraste. Existe discreta falta de aposición de la prótesis contra la pared aórtica en su extremo distal, sin identificar reflujo retrógrado. El diámetro máximo la aorta descendente mide 35 mm a nivel del segmento tratado y no muestra cambios significativos de diámetro respecto estudio previo. Los restantes segmentos de la aorta torácica de calibre conservado, con placas ateromatosas hipodensas y pequeñas calcificaciones, mayores en el arco aórtico. Válvula aórtica de morfología tricúspide, con leve calcificación. Normal origen de los vasos coronarios. Medidas aproximadas de la raíz y aorta torácica son: Anillo 26 x 20 mm. Región sinusal 33 x 33 x 35 mm. Unión seno tubular 32 mm. Aorta torácica ascendente 38 mm. Arco aórtico proximal 25,9 mm y distal 26mm Aorta torácica descendente proximal 30 mm. Aorta torácica en tercio medio 35 mm. A nivel del diafragma 28mm. Troncos vasculares supraaórticos elongados y con algunas placas ateromatosas, sin determinar estenosis significativas. Como variante anatómica de la arteria vertebral izquierda nace del arco aórtico y el tronco arterial braquiocefálico y la carótida común izquierda tienen un origen común. Ya no se visualiza la rama intercostal derecha dilatada, posiblemente excluida por la prótesis. Tronco de la arteria pulmonar de 30 mm de diámetro. Corazón de tamaño normal. Ateromatosis coronaria. Linfonodos mediastínicos de tamaño normal. Superficies pleurales y pericardio sin alteraciones. Árbol traqueo-bronquial principal permeable. Algunos bronquios dilatados en ambas bases pulmonares. Secreciones escasas en tráquea y bronquios fuente derecho. Ascenso del hemidiafragma derecho. No se observan nódulos sospechosos ni focos de condensación. Bandas atelectásicas bibasales, mayores a izquierda. Esqueleto torácico sin lesiones agresivas. Esclerosis en cuerpo de escápula derecha, que puede corresponder a enostosis. Cambios degenerativos de la columna dorsal. Bocio nodular con extensión al mediastino superior, sin cambios.
Impresión: Control de tratamiento endovascular de hematoma intramural Standford B, sin signos de complicación. Leve dilatación de la arteria pulmonar. Ateromatosis aórtica, coronaria y de vasos supraaórticos. Bocio nodular con extensión intratorácica.